TC de tórax
Hallazgos: Árbol traqueo-bronquial principal permeable. Condensación atelectásica del segmento basal lateral del LII. Atelectasias subsegmentarias en segmentos superiores de los lóbulos inferiores, con tenues opacidades en vidrio esmerilado centrilobulillares, también en el segmento ápico-posterior del LSI. Persisten dos pequeños nódulos de 3 y 4 mm en el segmento basal lateral del LID y otro pequeño nódulo de 2 mm en la periferia del segmento basal lateral del LII, sin cambios significativos respecto a examen previo. Superficies pleurales y pericardio sin alteraciones. Corazón de tamaño normal. Grandes vasos mediastínicos de calibre normal. Arteria subclavia derecha aberrante retroesofágica. Reservorio de quimioterapia en región pectoral izquierda, con catéter subclavio izquierdo con su extremo en vena cava superior. Linfonodos mediastínicos de tamaño normal. Esqueleto torácico sin lesiones.
Impresión: Condensación atelectásica del segmento basal lateral del LII, asociado a algunas opacidades en vidrio esmerilado centrilobulillares, hallazgos que pueden presentarse en el contexto de un cuadro infeccioso. Pequeños nódulos pulmonares de naturaleza indeterminada, sin cambios significativos respecto a examen previo.